Hallazgos:
Vía aérea principal permeable. No se observa focos de condensación ni nódulos pulmonares sospechosos. Tampoco derrame pleural. Bandas atelectásicas bibasales, mayores a izquierda. Trazas de enfisema centroacinar. Grandes vasos mediastínicos permeables y de calibre conservado. Reservorio de quimioterapia subcutáneo en la pared torácica anterior derecha, con extremo de catéter en vena cava superior. Corazón de tamaño normal, no se observa derrame pericárdico. Hernia hiatal por deslizamiento. Prótesis mamarias bilaterales. No se observan lesiones óseas de carácter agresivo ni adenopatías.

Impresión:
Hernia hiatal. Atelectasias bibasales.